TC de tórax
Hallazgos: Vía aérea principal permeable. No se observa focos de condensación ni nódulos pulmonares. Bula subpleural en el segmento basal posterior del lóbulo inferior derecho de 26 mm. No se observa derrame pleural. Grandes vasos mediastínicos permeables y de calibre normal, con escasas placas de ateroma hipodensas parietales en la aorta. Corazón de tamaño normal, no se observa derrame pericárdico. No se observan adenopatías. Reservorio de quimioterapia pectoral subcutáneo derecho con extremo distal del catéter en vena cava superior. No se observa lesiones óseas destructivas o traumáticas.
Impresión: Sin evidencias de diseminación secundaria. Ateromatosis aórtica leve.